TC de tórax
Hallazgos: Examen técnicamente adecuado, con buena opacificación de la arteria pulmonar y sus ramas. No se observan defectos de llene en el árbol arterial pulmonar compatibles con trombos. Tronco de la arteria pulmonar de 22 mm de diámetro. Cámaras cardiacas de tamaño conservado, con relación VD/VI < 1. Grandes vasos mediastínicos sin alteraciones. Escasa ateromatosis calcificada de los vasos supraaórticos, del cayado aórtico y la aorta descendente. Placas de ateroma en la arteria coronaria. No se observan linfonodos mediastínicos aumentados de tamaño. Superficies pleurales y pericardio sin alteraciones. Árbol traqueo-bronquial principal permeable. Pulmones sin imágenes de condensación ni nódulos sospechosos. Mínimas opacidades en vidrio esmerilado bilaterales de aspecto inespecífico. Lesión ósea cistoídea ovalada con bordes escleróticos de 10 mm de diámetro en el cuerpo vertebral de D5. No se observan lesiones óseas traumáticas ni destructivas.
Impresión: Examen sin evidencias de tromboembolismo pulmonar. Ateromatosis cálcica marginal aórtica y coronaria.